HALLAZGOS:
Árbol tráqueo-bronquial principal permeable. Grandes vasos mediastínicos de trayecto y calibre normal. Pulmones bien insuflados, sin sombras de condensación Pequeño nodulo pulmonar del lobulo inferior izquierdo y lobulo medio sin variaciones. No se observa derrame pleural. No se observa linfonodos mediastínicos aumentados de tamaño. Corazón de tamaño normal.

IMPRESIÓN:
Pequeños nódulos pulmonares de aspecto benigno (estables en tamaño en dos años de seguimiento).